Hallazgos:
El examen muestra un defecto de llene luminal central, hipodenso, desde la bifurcación de la arteria pulmonar derecha que se extiende por la arteria interlobar hasta las ramas para los segmentos basales posterior y lateral del LID, compatibles con trombos agudos. Árbol traqueo-bronquial principal permeable. No se observa focos de condensación ni áreas sugerentes de infarto pulmonar. Nódulos pulmonares bilaterales, distribuidos al azar, compatibles con metástasis. No se observa variaciones de tamaño ni número significativas respecto a estudio previo. El nódulo de mayor tamaño mide 13 mm de diámetro y se ubica en el segmento ápicoposterior de LSI (I: 125). No han aparecido nuevos nódulos. Cámaras cardiacas de tamaño conservado, con relación VD/VI < 1. Restantes vasos mediastínicos sin alteraciones. El tronco de la arteria pulmonar de 23 mm de diámetro. Reservorio de quimioterapia en el plano subcutáneo de la región pectoral derecha con extremo distal de su catéter en la aurícula derecha. No se observa linfonodos mediastínicos ni axilares aumentados de tamaño. Superficies pleurales y pericardio sin alteraciones. Esqueleto torácico sin lesiones traumáticas ni infiltrativas evidentes.

Impresión diagnóstica:
Tromboembolismo pulmonar agudo de la rama interlobar derecha, sin signos de sobrecarga ventricular derecha. Nódulos pulmonares compatibles con metástasis, sin cambios significativos respecto a estudios previos. NOTA: Se notifica a paciente y se deriva a servicio de urgencia o médico tratante.